Tomografía computada de tórax

Hallazgos:
Examen técnicamente adecuado, con buena opacificación de la arteria pulmonar y sus ramas. Defectos de llene centrales en ramas segmentarias para el anterior del lóbulo superior derecho, basal anterior y lateral del lóbulo inferior derecho, y subsegmentaria basal posterior del lóbulo inferior izquierdo. Existe también un defecto de llene excéntrico en la rama segmentaria para el apical de lóbulo superior derecho. No hay defectos de en las ramas principales derecha e izquierda de la arteria pulmonar. El tronco de la arteria pulmonar mide 27 mm de diámetro, similar al diámetro aórtico a ese nivel. Cámaras cardiacas de tamaño conservado, con rectificación del septo interventricular, con relación VD/VI límite normal. Existe una trombosis antigua de la vena subclavia derecha que se extiende a la vena cava superior, la cual está disminuida de calibre, y presenta múltiples colaterales mediastínicas y cervicales derechas. El resto de los grandes vasos mediastínicos sin alteraciones. Múltiples adenopatías mediastínicas, las mayores de ellas paratraqueales inferiores izquierdas, hiliares bilaterales y subcarinales para mayor tamaño de 12 mm de diámetro menor. Superficies pleurales y pericardio sin alteraciones. Árbol traqueo-bronquial principal permeable. Múltiples opacidades en vidrio esmerilado con patrón en mosaico de distribución difusa. Opacidades reticulares bibasales asociadas a atelectasias por tracción, con respeto subpleural. Múltiples nódulos pulmonares sólidos bilaterales, el mayor de ellos de 10 mm común del segmento superior del lóbulo superior izquierdo. Esqueleto torácico sin evidencia de lesión ósea destructiva

Impresión:
Tromboembolismo pulmonar, sin signos categoricos de sobrecarga ventricular derecha. Algunos sugerentes de cronicidad. Trombosis oclusiva cronica antigua de la vena cava superior y la subclavia derecha, con múltiples colaterales mediastínicas y cervicales. Opacidades reticulares bibasales asociado a atelectasias por tracción con respeto subpleural, que puede estar en contexto de enfermedad pulmonar fibrótica (NSIP?) Nódulos sólidos bilaterales y adenopatías mediastínicas, en contexto de compromiso secundario de cáncer conocido.